DESCRIPCIÓN DE HALLAZGOS: Vía aérea principal permeable. No se observa imágenes de condensación. Atelectasias subsegmentarias de los lóbulos inferiores. Algunos nódulos pulmonares bilaterales, el mayor de 8 mm en el segmento basal anteromedial del lóbulo inferior izquierdo, que no han variado de tamaño respecto de examen previo. No se observa derrame pleural ni neumotórax. Grandes vasos mediastínicos de trayecto y calibre normales, con algunas placas de ateroma parcialmente calcificadas aórticas. Corazón de tamaño normal. Calcificaciones en arterias coronarias. Linfonodos mediastínicos de hasta 10 mm a nivel paratraqueal inferior derecho, sin cambios. Hernia hiatal por deslizamiento. Reservorio de quimioterapia en pared torácica anterior izquierda, con catéter con extremo insinuado en vena cava superior.
IMPRESIÓN: Nódulos pulmonares bilaterales, estables en tamaño. Ateromatosis cálcica aórtica y arterias coronarias. Hernia hiatal por deslizamiento.